Hallazgos:
Examen técnicamente limitado por artefacto de movimiento y adquisición en espiración. Vía aérea principal permeable. Leve dilatación bronquial en el lóbulo medio. No se observa imágenes de condensación. Pequeños nódulos pulmonares de hasta 3 mm, ubicados en segmento apical del lóbulo superior derecho (imagen 69, serie 3), segmento lateral del lóbulo medio (imagen 161, serie 3) y segmento anterior del lóbulo superior izquierdo (imagen 150, serie 3). Bronquioloectasias focales en segmento apico - posterior del lóbulo superior izquierdo, en relación a nódulo calcificado periférico. Superficies pleurales y pericardio sin alteraciones. No se observa derrame. Corazón de tamaño normal. Grandes vasos mediastínicos de calibre y trayecto conservado. Linfonodos mediastínicos y axilares de tamaño normal. Linfonodo retropectoral izquierdo de 14 mm el eje mayor y linfonodo retrocrural derecho de 7 mm. No se observa lesiones óseas destructivas. Cambios degenerativos en columna dorsal.

Impresión:
Pequeño nódulos pulmonares de naturaleza indeterminada. Pequeña adenopatía retropectoral izquierda.